Descripción de hallazgos:
Árbol tráqueo-bronquial principal permeable con algunas secreciones en el lumen traqueal. Extenso compromiso fibrótico pulmonar bilateral, tanto peribroncovascular como periférico, afectando todos los lóbulos pulmonares, con leve gradiente céfalo-caudal, caracterizado por opacidades reticulares, bronquiectasias y bronquiolectasias por tracción y algunos focos de panalización en lóbulo medio y lóbulo inferior derecho, que ha aumentado significativamente respecto a examen previo, especialmente en los lóbulos inferiores, ya que antes predominaba el vidrio esmerilado. También hay leve engrosamiento septal y áreas parcheadas de vidrio esmerilado principalmente en los lóbulos superiores. Quiste pulmonar aislado de 15 mm en el segmento posterior del LSD. Pulmones sin imágenes de condensación ni nódulos sospechosos. Áreas focales de engrosamiento pleural en ambos ápices pulmonares, más acentuado a derecha, con algunas calcificaciones. Grandes vasos mediastínicos de trayecto normal. Dilatación del tronco de la arteria pulmonar, mide 34 mm. Calcificaciones parietales aórticas y de vasos supraaórticos. Corazón aumentado de tamaño, principalmente por crecimiento de la aurícula izquierda. Anillo de plastía mitral y calcificaciones coronarias. Algunos linfonodos mediastínicos de hasta 10 mm. Fractura por aplastamiento del cuerpo vertebral D12, con preservación del muro posterior vertebral y leve acuñamiento anterior del cuerpo vertebral T6. Alambres de esternotomía, con fractura de la primera asa. Electrodos epicárdicos.

Impresión:
Enfermedad pulmonar intersticial difusa con fibrosis, inconsistente con UIP, con significativa progresión respecto a examen previo. El vidrio esmerilado y el engrosamiento septal de los lóbulos superiores pueden traducir congestión sobreagregada. Dilatación de la arteria pulmonar. Cardiomegalia. Fractura por aplastamiento de D12 y leve acuñamiento de T6. Ateromatosis aortocoronaria y de vasos supraaórticos.